Descripción de hallazgos:
Traquea y bronquios permeables, de calibre conservado. Parénquima pulmonar sin focos de condensación. Persiste un nódulo de 4 mm en el LM, sin cambios con respecto al estudio anterior. Superficies pleurales normales, sin derrame. Grandes vasos mediastino de trayecto y calibre normal. Corazón de tamaño normal. No se observan linfonodos hiliares o mediastínicos aumentados de tamaño. No se definen lesiones óseas.

Impresión:
Examen sin hallazgos sugerentes de diseminación de su enfermedad en el tórax.